Tomografía computada de tórax
Hallazgos: Árbol traqueo bronquial principal permeable, con engrosamiento de sus paredes, sin cambios. Los focos de relleno alveolar, previamente descritos en LM, ambos lóbulos inferiores y segmento posterior del LSD, han disminuido de densidad y extensión, persistiendo opacidades centrolobulillares y en vidrio esmerilado. Han aparecido opacidades focales peribroncovasculares en vidrio esmerilado, en el LSD, inespecíficas.. No han aparecido otras imágenes de condensación. Opacidades reticulares periféricas asociado a bronquiectasias y bronquiolectasias por tracción, de predominio basal derecho, sin cambios significativos. Enfisema pulmonar de predominio paraseptal sin cambios. No se observa derrame pleural. Corazón y grandes vasos sin variaciones. Ateromatosis calcificada aorto-coronaria, sin cambios. No se observa derrame pericárdico. Grandes vasos mediastínicos de calibre y trayecto normales. Ateromatosis cálcica aórtica y de vasos supra aórticos. Persisten linfonodos mediastínicos e hiliares bilaterales aumentados de tamaño hasta 18 mm, sin cambios. No se observan lesiones óseas traumáticas ni destructivas en el esqueleto torácica.
Impresión diagnóstica: Significativa disminución de densidad y extensión de los focos de condensación, persistiendo vidrio esmerilado y opacidades centrolobulillares en las áreas previamente comprometidas Enfisema y enfermedad pulmonar intersticial, con fibrosis, sin cambios. Adenopatías mediastínicas e hiliares bilaterales sin variaciones.